Hallazgos: Árbol traqueo-bronquial principal permeable. Pulmones adecuadamente insuflados. No se observan focos de condensación. Dos nódulo sólidos, el del segmento anterior del LSD de mismo tamaño que en examen previo (imagen 91) y el nódulo del segmento ápico-posterior del LSI actualmente mide 3 mm, de menor tamaño que en estudio anterior. No se observan nódulos mayores a 4 mm. Superficies pleurales y mediastínica sin alteraciones. Corazón de tamaño normal. Grandes vasos mediastínicos de calibre y trayecto normales. No se observan linfonodos mediastínicos aumentados de tamaño. No se observan lesiones óseas traumáticas ni destructivas. Catéter de reservorio de quimioterapia yugular derecho con extremo distal en vena cava inferior.
Impresión: Nódulos pulmonares bilaterales sin cambios al comparar con el estudio previo.